Tomografía computada de tórax

Descripción de hallazgos:
Árbol traqueo bronquial principal permeable. No observo focos de condensación, ni nódulos pulmonares sospechosos. Opacidades lineales y engrosamiento subpleural en la regiones superiores de de ambos pulmones No observo derrame pleural. Finas bandas atelectásicas basales derechas. Corazón de tamaño normal. No observo derrame pericárdico. Grandes vasos mediastínicos de calibre y trayecto normales. Linfonodos mediastínicos de tamaño normal. Esqueleto torácico sin lesiones óseas traumáticas ni infiltrativas evidentes. Catéter venoso derecho con extremo distal en la vena cava superior. Reservorio de quimioterapia en hemitórax superior izquierdo, con extremo distal en vena innominada.

Impresión:
Finas bandas atelectásicas basales derechas. Engrosamiento subpleural superior bilateral que se sugiere controlar.